TOMOGRAFÍA COMPUTADA DE TÓRAX
DESCRIPCIÓN DE HALLAZGOS: Arbol traqueo bronquial principal permeable. En el parénquima pulmonar se visualiza dos pequeños nódulos periféricos, uno de 4 mm en segmento apical del lóbulo superior derecho, y otro de 4 mm, de base pleural en el segmento basal posterior del lóbulo inferior derecho, ambos ya presente en estudio previo (angioTAC de año 2008), sin variaciones significativas. Persiste atelectasia en banda asociada a bronquiectasias en el lóbulo superior izquierdo, de aspecto compatible con secuelas rectráctiles de neumonitis actínica. Tenue compromiso pulmonar difuso caracterizado por opacidades reticulares intralobulillares de distribución periférica y en lobulos inferiores, sin panalización ni bronquiectasias de leve mayor cuantia respecto a examen previo mencionado. No hay derrame pleural. En mediastino no se observa adenopatías. Aorta y arteria pulmonar de calibre normal. Corazón de tamaño normal. No se observa alteraciones en el pericardio.
IMPRESIÓN DIAGNÓSTICA: Control de Ca de mama. Pequeños nóduos pulmonares, estables. Discreto compromiso pulmonar difuso de aspecto intersticial. Secuelas retráctiles de neumonitis actínica en lóbulo superior izquierdo, estables.